Tomografía computada de tórax

Descripción de hallazgos:
Engrosamiento pleural anterior y superior derecho nodular que se acompaña de engrosamiento y realce de las hojas pleurales y severo derrame pleural ipsilateral, determinando efecto de masa sobre las estructuras de la línea media, desplazándolas en forma moderada hacia contralateral. Moderado neumotórax derecho. Hay colapso completo del pulmón derecho, con una masa con sólido - quística polilobulada de 12,3 cm en su eje mayor en el plano axial en el lóbulo inferior. Moderado derrame pleural izquierdo. También en la pleura a a izquierda se observa dos masas, una apicoposterior en el lóbulo superior y otra basal posterior, sólido quísticas, bien delimitadas, la mayor de 9,2 cm. El tronco arterial pulmonar tiene adecuado contraste, está permeable, así como sus ramas principales. Grandes vasos mediastínicos de calibre conservado. Arteria subclavia derecha aberrante, como variante anatómica. Corazón de tamaño conservado. No se observa derrame pericárdico. Reservorio de quimioterapia en hemitórax anterior derecho, con extremo distal de catéter en vena subclavia derecha. Línea adenopatía las Tráquea permeable. Opacidades lineales en el pulmón izquierdo, sin que focos de condensación. Adenopatía retrocrural derecha de 9 mm. Nódulo sólido del segmento anterior de lóbulo superior izquierdo de 4 mm. Esqueleto torácico sin lesiones destructivas.

Impresión diagnóstica:
Severo hidroneumotórax derecho. Masas pleurales izquierdas, engrosamiento pleural nodular izquierdo y masa pulmonar del lóbulo inferior derecho, de aspecto neoplásico. Sin evidencias de tromboembolismo pulmonar. Leve derrame pleural izquierdo. Pequeño nódulo pulmonar del lóbulo superior izquierdo de aspecto secundario. Adenopatía retrocrural derecha.